ANTECEDENTES CLINICOS: TEP. Se logra adecuada opacificación de la arteria pulmonar, la cual es de calibre normal. Defecto de llene que ocupa parcialmente el lumen de la arteria pulmonar para el segmento anterior del lóbulo superior derecho. Árbol traqueo bronquial permeable. Pulmones poco insuflados. Bandas atelectásicas basales subsegmentarias bilaterales. Leve derrame pleural bilateral. Corazón de tamaño normal. No hay dilatación del ventrículo derecho ni signos de derrame pericárdico. Vasos mediastínicos principales de configuración habitual. No se observan linfonodos mediastínicos aumentados de tamaño. Nódulo tiroideo a izquierda.

Impresión:
Signos de TEP en ramas de arteria pulmonar para el segmento anterior del lóbulo superior derecho. Bandas atelectásicas subsegmentarias bibasales. Derrame pleural bilateral.